Tomografía computada de tórax
Descripción de hallazgos: Árbol traqueo-bronquial principal permeable. No se observan focos de condensación. Pequeño nódulo de 2 mm en el segmento apical del lóbulo superior derecho (64), benigno. Superficies pleurales y pericardio sin alteraciones. Corazón de tamaño normal. Calcificaciones de arterias coronarias. Aumento del diámetro de aorta ascendente, mide hasta 41 mm. El resto de los vasos mediastínicos de calibre y trayecto conservado. Linfonodos calcificados paratraqueal bajo derecho e hiliar derecho. No se observan adenopatías. No se observan lesiones infiltrativas en esqueleto torácico. Cambios degenerativos en columna dorsal.
Impresión: Ateromatosis coronaria. Leve dilatación de aorta ascendente.